Informe de TC de tórax
Descripción de hallazgos: Árbol traqueobronquial principal permeable. No se observan imágenes de condensación ni opacidades en vidrio esmerilado. Pequeños nódulos de 3 y 4 mm en los segmentos superior y basal lateral del lóbulo inferior derecho. Quiste pulmonar de 7 mm en el LII. Superficies pleurales y pericardio sin alteraciones. Corazón de tamaño aumentado, por dilatación de las cámaras derechas y de la aurícula izquierda, con ateromatosis coronaria. Grandes vasos mediastínicos de calibre normal. Ateromatosis aórtica y de troncos arteriales supraórticos No se observan linfonodos mediastínicos, axilares ni cervicales bajos aumentados de tamaño. Engrosamiento parietal difuso trilaminar del esófago, de aspecto inflamatorio. Esqueleto torácico sin lesiones de aspecto agresivo. Cambios degenerativos de la columna dorsal.
Impresión diagnóstica: Pequeños nódulos pulmonares del lóbulo inferior derecho, de naturaleza indeterminada. Ateromatosis aortocoronaria y supraórtica. Cardiomegalia.